Informe de TC de tórax

Hallazgos:
Se obtiene adecuado contraste de la arteria pulmonar, la cual presenta un calibre de 20 mm medido previo a su bifurcación. No se observa imágenes que sugieran tromboembolía pumonar. En el segmento apical del lóbulo superior derecho se observa una masa cavitada de 8.3 x 7.5 cm, que amputa el bronquio lobar y el tronco de la arteria anterior derecho. Persiste el conglomerado de adenopatías perihiliares confluentes, subcarinales e hiliares contralaterales. Incontables nódulos pulmonares de distribución central periférica, en forma bilateral. Engrosamiento de los haces peribroncovasculares en especial hacia la base pulmonar izquierda y engrosamiento de los septos, probablemente en el contexto de linfangitis carcinomatosa. Corazón de tamaño conservado. No se observa derrame pleural ni signos de neumotórax. Como hallazgo adicional se observa múltiples imágenes hipodensas hepáticas, la mayor de ellas ubicada en el segmento VI de 4.7 cm. Masas suprarrenales bilaterales, que probablemente también se encuentran en el contexto de implantes secundarios.

Impresión diagnóstica:
Extensa masa pulmonar derecha abscedada, de origen neoplásico, asociado a múltiples nódulos pulmonares metastáticos. Examen negativo para tromboembolismo pulmonar. Múltiples lesiones hepáticas focales y masas suprarrenales bilaterales, compatibles con implantes secundarios.